Hallazgos: Árbol traqueo-bronquial principal permeable. Pulmones adecuadamente insuflados, sin imágenes de condensación. Se observan dos pequeños nódulos pulmonares de 3 mm en segmento superior LSD (Imagen 96) y en lóbulo medio (Imagen 155), Nódulo de 7 mm poligonal en lóbulo medio (Imagen 140), con aspecto de linfonodo intrapulmonar. Leve enfisema pulmonar paraseptal y algunos quistes aéreos aislados, de hasta 12 mm. Atelectasia subsegmentaria basal izquierda. No se observa derrame pleural. Corazón de tamaño normal. Pericardio sin derrame, con una fina calcificación a nivel lateral izquierdo. Calcificaciones en arterias coronarias. Dilatación del tronco de la arteria pulmonar, mide 37 mm. Adenopatía hiliar derecha de 10 mm. Esqueleto torácico sin lesiones destructivas evidentes. Nódulo hiperdenso de 12 mm en el plano dermo-epidérmico de la región pectoral derecha.
Impresión: Dilatación de la arteria pulmonar, sugerente de hipertensión pulmonar. Pequeños nódulos pulmonares derechos, de carácter indeterminado. Leve enfisema pulmonar y quistes pulmonares bilaterales. Ateromatosis coronaria. Nódulo dermo-epidérmico pectoral derecho, inespecífico.